Tomografía computada de tórax
Hallazgos: Vía aérea principal permeable, con algunas secreciones traqueobronquiales. No se observa imágenes de condensación ni nódulos sospechosos. Nódulo sólido pericisural de 6 mm en el segmento medial del LM (imagen 176), compatible con linfonodo. Superficies pleurales y pericardio sin alteraciones. Corazón de tamaño normal. Calcificaciones de vasos coronarios. Grandes vasos mediastínicos permeables, de calibre normal. Ateromatosis aórtica. No se observa linfonodos mediastínicos mayores de 10 mm. Pequeños linfonodos periesofágicos de hasta 6 mm. También se observa pequeños linfonodos cervical inferior y prevascular izquierda de 8 mm. No se identifica lesiones óseas destructivas. Fractura antigua del aspecto anterior del sexto arco costal derecho. Ascenso de la unión esofagogástrica hacia el tórax a través de una hernia hiatal de aproximadamente 35 mm. Tiroides aumentada de tamaño, con nódulo hipodenso izquierdo de 12 mm. Nódulo de baja densidad bien delimitado en relación al neuroforamen derecho de T9.
Impresión diagnóstica: Hernia hiatal. Linfonodos periesofágicos y cervicales inferiores izquierdos, inespecíficos. Nódulo tiroideo izquierdo. Pequeña lesión nodular neuroforaminal dorsal baja, pudiera corresponder a tumor de vaina neural. Ateromatosis aortocoronaria.